Informe de TC de tórax
Hallazgos: Árbol tráqueo-bronquial principal permeable. Grandes vasos mediastínicos de trayecto y calibre normal. Pulmones bien insuflados, sin imágenes de condensación. De los dos nódulos visibles en base izquierda en TC previa, uno persiste igual y el otro desapareció. Ha aparecido un quiste de 1cm en el lóbulo medio, de bordes definidos, pared fina, adosado a la pared, que no infiltra tejidos adyacentes. No se observa derrame pleural. No se observa linfonodos mediastínicos aumentados de tamaño. Corazón de tamaño normal. Ateromatosis aortica y coronaria.
Impresión: Quiste de 1cm en lóbulo medio, que puede corresponder a una secuela post infecciosa. Se sugiere controlar.